Tomografía computada de tórax
Hallazgos: Arbol traqueobronquial principal permeables sin lesiones endoluminales. Atelectasia pasiva en el lóbulo inferior derecho y parcial del lóbulo inferior izquierdo. No han variado los nódulos pulmonares descritos en estudio reciente. La aorta y la arteria pulmonar son de calibre normal y permeables, recambio valvular aórtico. Corazón de tamaño normal. No observo alteraciones del pericardio. Cerclaje de alambre esternal con esternotomía de aspecto consolidada. Derrame pleural derecho severo, con realce de aspecto lineal de las hojas pleurales. Derrame pleural izquierdo de leve cuantía, sin realce pleural. No se observa áreas de loculación del derrame. En mediastino se ven linfonodos aumentados de tamaño en la región paratraqueal inferior de hasta 9 mm. Esófago torácico de características normales. No han variado los hallazgos descritos a nivel vertebral.
Impresión: Derrame pleural bilateral mayor a derecha, con realce lineal de las hojas pleurales. No observo otros nódulos ni masas en relación a él. Atelectasias de ambos lóbulos inferiores mayor a derecha. Nódulos pulmonares. Fracturas por aplastamiento vertebrales múltiples.